Tomografía computada de tórax

Descripción de hallazgos:
Árbol traqueo-bronquial principal permeable. Pulmones sin imágenes de condensación. No se definen nódulos sospechosos mayores 6 mm. Nódulo sólido con patrón de calcificación benigna de 6 mm en el segmento medial del lóbulo medio (imagen 169). Dos opacidades subpleurales de 4 mm ubicados en el segmento basal medial del LID (imagen 211 y 267), de morfología poligonal, que pueden corresponder a linfonodos intrapulmonares. Fina banda atelectásica del LID. Superficies pleurales y pericardio sin alteraciones. Corazón de tamaño normal. Grandes vasos mediastínicos de trayecto y calibre normales. Ateromatosis mixta aórtica. No se observan linfonodos mediastínicos aumentados de tamaño. Esqueleto torácico sin lesiones infiltrativas. Imagen esclerótica del 7ª arco posterior derecho, con densidad cercana a 1000 UH, que puede corresponder a un foco de enostosis.

Impresión:
Estudio torácico sin evidencia de diseminación de primario conocido. Ateromatosis aórtica.